Descripción de hallazgos: Árbol traqueo-bronquial principal permeable. No se identifica imágenes de condensación. Persiste sin cambios significativos el nódulo subsólido de 5 mm ubicado en el segmento basal lateral del lóbulo inferior izquierdo (imagen 175). No han aparecido nuevos nódulos. Superficies pleurales y pericardio sin alteraciones. Corazón de tamaño normal. Grandes vasos mediastínicos de trayecto y calibre normales. No se observa linfonodos mediastínicos aumentados de tamaño. Esqueleto torácico sin lesiones traumáticas ni infiltrativas evidentes.
Impresión: Nódulo subsólido del lóbulo inferior izquierdo sin cambios significativos respecto a examen previo de hace 3 años.